TC de tórax

Descripción de hallazgos:
Tráquea y bronquios permeables y de calibre normal. No se observan focos de consolidación. Escasas opacidades en vidrio esmerilado de distribución peri bronquial y periférica. Derrame pleural bilateral. Condensación pleural asociada al derrame. Grandes vasos de configuración y calibre normal. Corazón de tamaño normal. Linfonodos mediastínicos sin alteraciones. Placas calcificadas en la aorta.

Impresión diagnóstica:
Leve derrame pleural bilateral. Condensación subpleural basal bilateral asociada al derrame. Aterosclerosis aórtica.